TC DE TÓRAX
HALLAZGOS: Se obtuvo un adecuado contraste en el territorio arterial pulmonar con la inyección de medio de contraste endovenoso, hubo moderado artefacto de movimiento respiratorio. El tronco y las ramas de la arteria pulmonar se ven permeables y de calibre dentro de límites normales, el tronco de la arteria pulmonar mide 2,5 cm. No se encuentra engrosamientos parietales ni ramas ocluidas. La permeabilidad se demuestra hasta el nivel segmentario. El parénquima pulmonar es de densidad homogenea, persisten nódulos descritos en estudio previo, sin variaciones significativas. Atelectasia pasiva de la porción dependiente de ambos lóbulos inferiores y en segmento lingular inferior. El corazón se ve globalmente aumentado de tamaño, destaca dilatación de las cavidades derechas, hay abundante reflujo de medio de contraste hacia la vena cava inferior y hepáticas, moderado derrame pericárdico. Calcificaciones del anillo mitral y del plano valvular aórtico. Aorta torácica de calibre normal, con significativa ateromatosis del arco incluyendo placas de hasta 5 mm de espesor, calcificaciones en arterias coronarias. Arbol traqueobronquial principal permeable. Leve dilatación difusa del esófago torácico.
IMPRESIÓN: Sin evidencias de tromboembolismo pulmonar crónico. Cardiomegalia global, dilatación de cavidades derechas y evidencias de reflujo tricuspideo. Significativa ateromatosis del arco aórtico, ateromatosis coronaria. Leve derrame pleural bilateral.